Descripción de hallazgos:
Árbol traqueo-bronquial principal permeable. Opacidades anulares apicales bilaterales, de aspecto residual, de hasta 12 mm a derecha. No se observan focos de condensación ni nódulos sospechosos. Moderado derrame pleural derecho asociado a atelectasia del lóbulo inferior, sin signos de tabicación. Con uso de contraste no se observa evidente engrosamiento pleural. Corazón de tamaño normal. Pericardio sin alteraciones. Grandes vasos mediastínicos de trayecto y calibre normales. No se observan linfonodos mediastínicos mayores a 10 mm. Esqueleto torácico sin lesiones traumáticas ni infiltrativas evidentes.

Impresión diagnóstica:
Moderado derrame pleural derecho. Atelectasia del lóbulo inferior derecho.